ANTECEDENTES:
Tos crónica en estudio.

DESCRIPCIÓN DE HALLAZGOS:
Algunos artefactos de movimiento que limitan parcialmente la evaluación. Tráquea y bronquios permeables, de calibre conservado. No se observan focos de condensación ni nódulos sospechosos. Nódulo en la cisura mayor izquierda de 5 mm, con mayor probabilidad un linfonodo. No se observa derrame pleural. Aorta torácica y arteria pulmonar de calibre conservado. Corazón de tamaño normal. No se observan adenopatías hiliares o mediastínicas. Pequeña hernia hiatal por deslizamiento. Fractura de la plataforma superior del cuerpo vertebral de L1.

IMPRESIÓN:
Pequeña hernia hiatal.